Informe de TC de tórax

Hallazgos:
Tráquea y bronquios de calibre normal, permeables. No se identifican compromiso intersticial ni áreas de condensación pulmonar. Nódulos de 3 y 1 mm en segmento apical del lóbulo superior derecho, calcificados, con caracteres de granulomas. No hay evidencias de derrame pleural. Corazón de tamaño normal. Imagen hipodensa de carácter quístico de 20 mm pericárdica anterior derecha. No se observa derrame pericárdico. Arteria pulmonar de calibre normal. Aorta de calibre y trayecto normales, con placas de ateroma calcificadas en el cayado. Divertículo aórtico como variante de la normalidad Vena cava superior y tronco vasculares supraaórticos de calibre normales. Linfonodos calcificado paratraqueal derecho. No se identifican adenopatías mediastínicas ni axilares. Leve ascenso la unión esofagogástrica, con caracteres de hernia de hiato por deslizamiento. Paredes torácicas sin lesiones. Lesión nodular grasa 25 mm en el aspecto superior del músculo dorsal ancho de estirpe lipomatoso. No se identifican lesiones óseas. Cambios degenerativos de la columna dorsal. Leve inclinación esternal que determina discreta deformidad anterior del tórax como variante de la normalidad.

Impresión diagnóstica:
Hernia del hiato por deslizamiento. Pequeño quiste pericárdico. Leve ateromatosis aórtica. Lesión lipomatosa intramuscular en pared lateral inferior derecha del tórax.